Tomografía computada de tórax

Descripción de hallazgos:
Foco de condensación y necrosis pulmonar del lóbulo inferior ha disminuido al comparar con estudio anterior. También ha disminuido el derrame pleural, sin embargo persisten signos de cambios inflamatorios de la pleura parietal, que comprometen también el tejiido adiposo extrapleural. Han regresado los otros focos de relleno alveolar y vidrio esmerilado visualizado en estudio anteriorn en ambos campos pulmonares. Persisten algunas opacidades nodulares en el lóbulo inferior izquierdo. Enfisema pulmonar. Corazón y grandes vasos sin variaciones. Linfonodos hiliares y mediastínicos sin cambios.